Tomografía computada de tórax
Descripción de hallazgos: Traquea y bronquios principales permeables. No se identifica focos de condensación en ambos campos pulmonares. Algunas bandas fibrosas apicales bilaterales. Pequeño nódulo de 4 mm en segmento basal posterior de lóbulo inferior izquierdo. No se identifica derrame pleural. Aorta de calibre conservado, permeable. No se identifica linfonodos mediastínicos mayores de 10 mm. de diámetro. Corazón de tamaño normal. No se identifica derrame pericárdico.
Impresión: Pequeño nódulo en lóbulo inferior izquierdo.